Tomografía computada de tórax
Hallazgos: Estudio limitado por artefacto de movimiento respiratorio. Vía aérea principal permeable. Opacidades pulmonares mal delimitadas de relleno alveolar y en vidrio esmerilado retractiles, algunas con patrón perilobulillar, que contactan la pleura. No observo panalización. No se observa derrame pleural. Corazón de tamaño normal. No se observa derrame pleural. Grandes vasos mediastínicos directa de calibre normal. Calcificaciones parietales de la aorta. No se observan linfonodos aumentados de tamaño. Esqueleto torácico sin lesiones traumáticas ni destructivas. Cambios degenerativos en columna dorsal.
Impresión diagnóstica: La alteración pulmonar descrita probablemente corresponde a evolución de neumonía organizada. Nódulo pulmonar derecho, se sugiere controlar en 12 meses.